TC de tórax

Antecedentes clínicos de osteosarcoma metastásico en control. Se dispone de tomografía computada previa del 28 de mayo de 2018 para comparar. Tráquea y bronquios de calibre normal, permeables. Secuelas quirúrgicas de metastasectomía pulmonar bilateral. Un nódulo central perivascular del lóbulo inferior izquierdo se han calcificado y mide 23 mm, previamente de 27 mm. Nódulo no calcificado del lóbulo inferior izquierdo de 29 mm, previamente 13 mm. Incremento de tamaño de nódulo en língula de 7 mm en la actualidad siendo previamente de 3 mm. Persisten nódulos en segmento apical del lóbulo superior derecho de 2 mm que no ha variado significativamente de tamaño respecto al control previo. Se ha agregado además nódulo no mayor de 1 mm en lóbulo superior izquierdo no visible en estudio previo. Persiste derrame pleural bilateral, de predominio izquierdo. Masas pleurales posteriores que miden 2.5 cm a derecha y 6 cm a izquierda evidentes tras la administración de contraste endovenoso. El nódulo pleural izquierdo evidencia infiltración diafragmática inferior. Corazón de tamaño normal. Arteria pulmonar sin variación. Aorta de calibre y trayecto normales. Catéter de quimioterapia con extremo distal en vena cava superior. No se han agregado adenopatías mediastínicas ni axilares. Lesiones osteoblásticas en 6ª arco costal derecha, que evidencia incremento de tamaño respecto del control previo. Se observa incremento de tamaño de lesión blástica en glena izquierda y en cuerpo vertebral de T7. Manubrio esternal sin variación.

Impresión:
Control osteosarcoma. Incremento de tamaño de algunos nódulos pulmonares y aparición de pequeños nódulos respecto del control previo que corresponden a compromiso por su enfermedad de base. Uno de los nódulos pulmonares en lóbulo inferior izquierdo ha disminuido de tamaño y se ha calcificado. Incremento del tamaño de masas pleurales bilaterales, mayor izquierda, con infiltración de diafragma. Incremento del tamaño de lesiones blásticas en costillas, cuerpo vertebral de T7 y escapula izquierda de carácter secundario.